Hallazgos:
Tubo endotraqueal con su extremo distal a 3.9 cm de la carina Vía venosa central subclavia derecha con su extremo distal en aurícula derecha Sonda enteral con su extremo distal en abdomen. Aorta y vasos supraoórticos de calibre conservado y permeables. Arteria carótida común derecha es rema del tronco braquiocefálico. Placas de ateromatosis calcica en arco aortico, no oclusivas. Tronco de arteria pulmonar de calibre normal, hasta 26 mm de diámetro transverso. Cavidades cardiacas de tamaño normal. No se observa derrame pericardico. Condensaciones atelectásicas de ambos lóbulos inferiores. Ha disminuido el derrame pleural bibasal No se observa neumotórax.

Impresión:
Condensación y atelectasia de segmentos basales bilaterales sin cambio respecto a examen previo. Derrame pleural bilateral, de menor cuantía que en examen previo. Ateromatosis calcica aortica